Tomografía computada de tórax

Descripción de hallazgos:
Tráquea y bronquios principales permeables. Los diminutos nódulos pulmonares descritos en estudio previo no han presentando variación y no se observan nuevos nódulos. No hay evidentes derrame pleural ni pericárdico. Aorta y arteria pulmonar de calibre y trayecto normal. Silueta cardiaca de tamaño normal. Los cortes abdominales no se identifica el bazo, y hay múltiples esplenulos en lecho.

Impresión:
Control de neoplasia de tiroides, sin variaciones significativas respecto a control previo.